TC DE TÓRAX
DESCRIPCIÓN DE HALLAZGOS: Vía aérea principal permeable, con secreciones en el lumen de la tráquea. Discreta dilatación cilíndrica bronquial en los lóbulos inferiores. Pequeño nódulo subpleural en el lóbulo medio 4 mm, de aspecto no agresivo. No se observa nódulos de carácter sospechoso. Mínimo enfisema pulmonar centrolobulillar. No se observa derrame pleural. Grandes vasos mediastínicos permeables y de calibre normal. Corazón de tamaño normal. No se observa derrame pericárdico. No se observa adenopatías. Pequeños nódulos hipodensos tiroideos bilaterales. Cambios quirúrgicos en la unión gastroesofágica, con fundoplicatura levemente ascendida al tórax. Pequeña hernia diafragmática posterior derecha, con contenido adiposo, sin signos de complicación. Esqueleto torácico sin lesiones destructivas. Imágenes focales hipodensas hepáticas de hasta 35 mm, de aspecto quístico.
IMPRESIÓN: Cambios quirúrgicos de la unión gastroesofágica, con pequeña hernia hiatal por deslizamiento. Pequeños nódulos tiroideos bilaterales. Mínimo enfisema pulmonar.